Informe de TC de tórax

Hallazgos:
Tráquea y bronquios principales permeables y de calibre normal. En el segmento apical del lóbulo superior derecho se observa una pequeña opacidad nodular no mayor de 4 mm. No se observan otras formaciones nodulares en el parénquima pulmonar, focos de condensación ni signos de compromiso intersticial. Superficies pleurales normales. En el mediastino los grandes vasos tienen configuración y calibre conservado. Corazón de tamaño normal. Linfonodos mediastínicos de tamaño normal.

Impresión:
Pequeña opacidad nodular en el segmento apical del lóbulo superior derecho, más probablemente un hallazgo benigno. Se sugiere control